TC de tórax

Antecedentes clínicos:
EPOC exacerbado. Obs neumonía.

Hallazgos:
Artefactos de movimientos en las regiones inferiores que dificulta la interpretación. Bronquiectasias varicosas difusas bilaterales en todos los lóbulos y algunas bronquiectasias quísticas en el lóbulo medio. Disminución de volumen del lóbulo medio, língula y del lóbulo inferior izquierdo. Signos de atrapamiento aéreo en el lóbulo superior izquierdo y lóbulo inferior derecho. En los segmentos basales se visualizan impactación mucosa extensa de la vía aérea, particularmente en el lóbulo inferior izquierdo. No se observan focos de condensación o evidente vidrio esmerilado. No se identifican nódulos sospechosos. Banda atelectásica basal izquierda. Leve enfisema pulmonar centrolobulillar. Pleura normal. Aorta de trayecto y calibre conservado. Placas de calcio la pared aórtica y arterias coronarias. Aumento calibre del tronco de la arteria pulmonar, mide 30 y 100 linfonodos mediastínicos e hiliares de tamaño normal, algunos de ellos calcificados. Esófago de grosor conservado. Estructura ósea sin lesiones destructivas o infiltrativas.

Impresión diagnóstica:
Extensas bronquiectasias bilaterales. Impactación mucosa en la vía aérea, particularmente destacada en el LII. Signos de atrapamiento aéreo. Aumento de calibre de la arteria pulmonar. Aterosclerosis aórtica y coronaria.